Hallazgos:
Traquea y bronquios principales permeables. Ascenso del diafragma. Ha disminuido significativamente las áreas de vidrio esmerilado en ambos pulmones al comparar con examen previo. Algunos focos de condensación peribronquial en las regiones mediales y basales, algunos con cambios fibrosos asociados. Engrosamiento de algunos septos interlobulillares escasos. Bandas atelectásicas y/o cicatriciales bilaterales. Grandes vasos mediastínicos de trayecto y calibre normal. La aorta ascendente mide 24 mm y la descendente mide 21 mm. El tronco de la arteria pulmonar mide 26 mm. No se observa derrame pleural ni neumotórax. Linfonodos mediastínicos levemente aumentados de tamaño. Corazón de tamaño normal. Leve cantidad de líquido pericárdico.

Impresión:
Disminución del compromiso pulmonar en vidrio esmerilado al comparar con estudio previo. Escasos focos de condensación y cambios fibrosos en el contexto de su enfermedad de base.